Informe de TC de tórax
Hallazgos: Árbol tráqueo-bronquial principal permeable. Tubo endotraqueal con extremo distal a 4,5 cms de la carina. Atelectasia de ambos lóbulos inferiores con broncograma aéreo. Derrame pleural derecho loculado, con realce pleural, de mayor cuantía que en examen previo. Derrame pleural izquierdo con tabicaciones en su interior que limitan lóculos, el mayor mide 7 x 5 x 2 cms. Algunos de estos compartimentos tienen burbujas de aire. La pleura está engrosada y realza con el contraste. Dentro de uno de los lóculos se identifica el extremo distal de un catéter pigtail. En el mediastino medio posterior se identifica una colección con nivel hidroaéreo que mide 11 x 8 x 9 cms , que rodea al esófago. Hay aumento difuso de la atenuación del tejido adiposo mediastínico. Esófago con prótesis cardial de lumen amplio, con sonda en su interior con extremo distal en estómago. Tamaño cardiaco en el límite superior de la normalidad. Escasa cantidad de derrame pericárdico. Grandes vasos mediastínicos de trayecto y calibre normales. Aorta con algunas calcificaciones parietales. Defecto de llene de la vena yugular interna izquierda compatible con trombo parcial. Vena yugular externa derecha prominente y vena yugular interna ipsilateral marcadamente disminuida de calibre. Adenopatías paratraqueal izquierda, pretraqueal y subcarinal sin cambios significativos. Catéter venoso subclavio derecho con extremo distal en la aurícula derecha.
Impresión diagnóstica: Mediastinitis con extensa colección hidroaérea. Derrame pleural bilateral loculado con signos sugerentes de empiema. Atelectasias pasivas sin cambios signicativos en relación a examen previo. Adenopatías mediastínicas sin cambios significativos. Trombosis parcial de la vena yugular interna izquierda.